TC de tórax

Descripción de hallazgos:
Tráquea y bronquios principales permeables. Nódulo pulmonar no calcificado de 4 mm en el segmento superior del lóbulo inferior derecho. Nódulo densamente calcificado de 2 mm en el segmento anterior del lóbulo superior derecho. No observo derrame pleural. En el mediastino no se observa adenopatías. Estructuras vasculares mediastínicas de calibre normal. Corazón de tamaño normal. No hay alteraciones pericárdicas. No observo alteraciones del esqueleto visible. Reservorio de quimioterapia en pared torácica superior izquierda, catéter con extremo distal a nivel de la vena cava superior.

Impresión diagnóstica:
Nódulo pulmonar de aspecto indeterminado en el lóbulo inferior derecho. Granuloma calcificado del lóbulo superior derecho.